TC DE TÓRAX
DESCRIPCIÓN DE HALLAZGOS: Adecuada opacificación de la arteria pulmonar hasta sus ramas segmentarias. No identifico defectos de llene sugerentes de tromboembolismo pulmonar. Tronco de la arteria pulmonar de calibre normal, mide 25mm. Corazón tamaño normal con adecuada relación de las cámaras ventriculares. Vía aérea central principal permeable, con algunas secreciones. Tubo traqueal a 49 mm de la carina, bien posicionado. Aumento en extensión y densidad de las opacidades pulmonares caracterizadas por extenso vidrio esmerilado y focos de condensación de predominio periférico, más abundantes hacia ambos lóbulos inferiores. Los focos de condensación, en contexto de paciente en posición prono, predominan hacia las regiones anteriores o en declive. Se asocia engrosamiento de los septos. Aorta torácica de calibre normal, con mínima calcificación en la región sinusal y arco aórtico. Adenopatía paratraqueal inferior izquierda e hiliares derechas en esta 13mm. No se observa derrame pleural ni pericárdico. Esqueleto torácico sin lesiones agresivas. Vía venosa central derecha con extremo distal en vena cava superior. Sonda enteral avanzada al abdomen.
IMPRESIÓN DIAGNÓSTICA: Estudio sin signos de tromboembolismo pulmonar. Aumento de las opacidades pulmonares bilaterales. Los focos de condensación actualmente predominan en regiones en declive. Leve ateromatosis aórtica. Resto sin cambios.